Antecedentes: Estenosis aórtica. Dilatación de aorta ascendente.
Hallazgos: Engrosamiento y gruesas calcificaciones en la válvula aórtica. La medidas de la aorta son las siguientes Anillo valvular: 37 mm Región sinusal: 40 mm. Unión signo tubular: 34 mm. Ascendente: 44 mm. Cayado: 28 mm. Descendente: 28 mm. Descendente distal: 22 mm. Placas de ateroma en el cayado y aorta descendente. Troncos supraaórticos permeables y calibre normal. Tronco de la arteria pulmonar de calibre conservado, mide 24 mm. Corazón con hipertrofia difusa del VI. No se observan trombos intracavitarios. Tráquea y bronquios permeables. No se observan focos de condensación. Banda atelectásicas basales posteriores bilaterales. No se observa derrame pleural. Estructura ósea sin lesiones destructivas o infiltrativas.
Impresión diagnóstica: Valvulopatía aórtica. Hipertrofia del VI. Dilatación de aorta ascendente. Aterosclerosis aórtica. Banda atelectásicas basales bilaterales.